TC de tórax
Antecedentes clínicos: TEC leve. Paciente con accidente de alta energía. Jinete.
Hallazgos: Vía aérea principal permeable. Pulmones adecuadamente insuflados. No se identifican focos de condensación, derrame pleural ni neumotórax. Tampoco se observan nódulos pulmonares de aspecto sospechoso. Corazón de tamaño normal, sin derrame pericárdico. Tenue opacidad de mediastino anterosuperior, sugiriendo timo involutivo. Principales vasos mediastínicos permeables, de calibre normal. No se observan linfonodos mediastínicos aumentados de tamaño. Pequeño engrosamiento en forma de placa pleural posterior izquierda, inespecífico. Parrilla costal sin lesión ósea traumática ni destructiva evidente.
Impresión diagnóstica: Placa pleural posterior izquierda, inespecífica. Se sugiere controlar. Examen sin otros hallazgos significativos.